Informe de TC de tórax
Descripción de hallazgos: Aorta torácica, abdominal y arterias iliacas comunes, iliacas internas e iliacas externas permeables y de calibre conservado. Vasos supraórticos permeables. Tronco celiaco y arteria mesentérica superior permeables, sin áreas de estenosis. Arteria mesentérica inferior permeable. Arterias renales permeables, de calibre conservado, sin áreas de estenosis. En situación infrarrenal y en bifurcación ilíaca común se observan algunas placas excéntricas hipodensas, que no determinan estenosis significativa. No se observan formaciones aneurismáticas. Eje porto-espleno-mesentérico y venas hepáticas permeables. Vena cava inferior y venas iliacas comunes, iliacas internas e iliacas externas permeables, de calibre y trayecto normales. Pulmones adecuadamente expandidos, sin focos de condensación ni masas pulmonares. Enfisema centrolobulillar y paraseptal de predominio apical. No se identifica derrame pleural ni adenopatías mediastínicas. Hígado de forma, tamaño y densidad normales, sin lesiones focales. Vía biliar de calibre normal. Vesícula biliar distendida, de pared fina, con contenido homogéneo. Páncreas, bazo, riñones y glándulas suprarrenales de forma y tamaño normales. No se observa nefrolitiasis ni hidronefrosis. Vejiga poco distendida, de pared no evaluable. Útero de tamaño normal. No se observan masas anexiales. Estómago distendido, de pared fina. Intestino delgado y colon de disposición y calibre normales. No se observa líquido libre peritoneal ni linfonodos retroperitoneales mayores a 10 mm.
Impresión: Ateromatosis aórtica infrarrenal no hemodinámicamente significativa. Enfisema pulmonar.